Hallazgos:
Vía aérea principal permeable. No se observa imágenes de condensación. Pequeños nódulos pulmonares bilaterales calcificados. No se observa derrame pleural ni neumotórax. Grandes vasos mediastínicos de trayecto y calibre normales. Linfonodos mediastínicos menores de 10 mm. Linfonod retrocrural sin cambios. Cambios post quirúrgicos en esófago distal.

Impresión:
Examen sin cambios significativos.